Informe de TC de tórax

Hallazgos:
Adecuada opacificación de la arteria pulmonar y de sus ramas principales, no identificando defectos de llene en el árbol arterial bronquial sugerentes de tromboembolismo agudo. Tronco de la arteria pulmonar de 24 mm. Corazón de tamaño normal, con adecuada relación de las cámaras ventriculares. No identifico trombos intracavitarios. Pericardio fino, sin derrame. No se observa derrame pleural. Grandes vasos mediastínicos de calibre normal. Como variante anatómica la carótida común izquierda nace del tronco arterioso braquiocefálico y la arteria vertebral izquierda desde el arco aórtico. Reservorio de quimioterapia pectoral derecho y su catéter venoso yugular derecho con extremo distal en aurícula derecha. Vía aérea central principal permeable. Parénquima pulmonar sin focos de condensación. Nódulos pulmonares bilaterales y una masa pulmonar izquierda de aspecto secundarios. Destacan al menos tres lesiones cavitadas, las de mayor tamaño un nódulo de 27 mm en el segmento superior del lóbulo inferior derecho y la masa del segmento superior del lóbulo inferior izquierdo de 32 mm. Un pequeño nódulo de 11 mm en segmento basal lateral del lóbulo inferior izquierdo, también cavitado. Linfonodos mediastínicos menores de 10 mm. Calcificación en linfonodo hiliar derecho. Esqueleto torácico sin lesiones destructivas evidentes. Glándula tiroides aumentada de tamaño.

Impresión diagnóstica:
Estudio negativo para tromboembolismo pulmonar. Nódulos pulmonares bilaterales y masa pulmonar izquierda, algunas cavitadas, de aspecto secundario. Bocio.